Informe de TC de tórax
Descripción de hallazgos: Disminución de volumen en el lóbulo inferior izquierdo que compromete los segmentos superior, posterior y lateral asociado a bronquiectasias varicosas, imagen de ocupación del espacio aéreo y engrosamiento pleural. La disminución de volumen tiene el aspecto de una atelectasia redonda. En el lóbulo superior izquierdo también se observan algunas bronquiectasias varicosas en el segmento ápico-posterior y la língula que se asocian a algunos nódulos centrolobulillares que representan exudado en la vía aérea distal. Hay disminución de densidad del parénquima y de la vascularización en el lóbulo superior, que sugiere una enfermedad obstructiva de la vía aérea distal. Estas alteraciones no presentan cambios al comparar con estudio anterior. En el pulmón derecho se visualiza engrosamiento de paredes bronquiales en las regiones centrales, de aspecto inflamatorio con irregularidad de paredes bronquiales. No se observa dilatación, focos de condensación ni nódulos. Grandes vasos de configuración y calibre normal. Pequeño traqueocele superior. Corazón de tamaño conservado. Ateromatosis aórtica y de arterias coronarias.
Impresión: Bronquiectasias en el lóbulo inferior izquierdo asociado a atelectasia redonda. Bronquiectasias en el lóbulo superior izquierdo, asociado a pequeños nódulos correspondientes a exudado en la vía aérea distal y signos de bronquiolitis obstructiva. Ateromatosis aórtica y de arterias coronarias.